Tomografía computada de tórax

Hallazgos:
Árbol traqueo-bronquial principal permeable. No se observa imágenes de condensación ni nódulos sospechosos. Superficies pleurales y pericardio sin alteraciones. Corazón de tamaño normal. Grandes vasos mediastínicos de trayecto y calibre normales. No se observa linfonodos mediastínicos aumentados de tamaño. No se observa lesiones óseas destructivas.

Impresión:
Examen sin hallazgos patológicos.